TC de tórax

Hallazgos:
tráquea y bronquios principales permeables. Pulmones poco insuflados, presentando atelectasia pasiva de los segmentos basales de los lóbulos inferiores, el parénquima insuflado no muestra signos de enfermedad intersticial ni otras alteraciones. Derrame pleural bilateral de moderada cuantía sin evidencia de encapsulamiento. Moderado derrame pericárdico de distribución circunferencial, asociado a engrosamiento del pericardio sin calcificaciones. Corazón de tamaño global conservado, calcificación moderada de la válvula aórtica, calcificación leve del anillo mitral. Dilatación del tronco de arteria pulmonar, alcanza 40 mm. Como variante anatómica se observa imagen de vena cava superior izquierda persistente.

Impresión:
Moderado derrame pleural bilateral asociado a atelectasia pasiva del parénquima pulmonar adyacente. Moderado derrame pericárdico, signos de pericarditis. Esclerosis calcificada de la válvula aórtica. Signos de hipertensión pulmonar. Vena cava superior izquierda persistente.